TC de tórax

Antecedentes:
Adenocarcinoma de recto bajo resecado.

Descripción de hallazgos:
Vía aérea permeable. Leve dilatación bronquial cilíndrica en segmentos basales de lóbulos inferiores. Nódulo de 5 mm en el segmento lateral del lóbulo medio (imagen 145). Nódulo de 4 mm en el segmento basal lateral izquierdo (imagen 206). Banda atelectásicas subsegmentarias basales. Banda cicatricial asociado a dilatación bronquial en el lóbulo medio. No se observan focos de condensación. Aorta de trayecto y calibre conservado con placas de ateroma parietales. Arteria pulmonar de calibre normal. Corazón normal. Linfonodos hiliares y mediastínicos de tamaño normal. Nódulo en relación al lóbulo tiroideo derecho de 24 mm, hipodenso, de contorno bien delimitado. Estructura ósea sin lesiones destructivas o infiltrativas. Nódulo mamario derecho de 15 mm, bien definido en y homogéneo.

Impresión:
Nódulos pulmonares de naturaleza indeterminada. Nódulo en mama derecha.